Hallazgos: Traque y bronquios permeables, de calibre conservado. Escasos cambios cicatriciales en los lóbulos superiores. Algunas opacidades pseudonodulares y nódulos menores de 10 mm inespecíficas. Disminución de volumen y condensación en el lóbulo inferior derecho con broncograma aéreo de similares características que en estudio previo. Leve derrame pleural bilateral, homogéneo, sin evidente engrosamiento pleural o masas. Leve neumotórax derecho. Tubo de drenaje pleural ingresando por al región lateral y basal derecha, apoyado en la superficie diafragmática. Leve enfisema de partes blandas derecho. Grandes vasos de trayecto y calibre normal. Arteriosclerosis aórtica y coronaria. Linfonodos hiliares y mediastínicos de tamaño normal. Corazón de tamaño normal. Leve cantidad de líquido pericárdico. En el cuerpo esternal se observa una lesión lítica asociado a una imagen nodular de partes blandas, esta última de 16 mm de diámetro.
Impresión diagnóstica: Leve derrame pleural bilateral. Leve neumotórax derecho. Condensación y atelectasia en el lóbulo inferior derecho. Lesión lítica del cuerpo esternal con componente de partes blandas asociado.